Tomografía computada de tórax
Descripción de hallazgos: Artefacto por movimiento respiratorio en las bases. Tráquea y bronquios principales permeables. No se observan focos de condensación ni nódulos de morfología sospechosa. Atelectasias subsegmentarias en los lóbulos inferiores. No se observa derrame pleural. Grandes vasos mediastínicos de trayecto y calibre habituales. Mínima ateromatosis calcificada aórtica. Corazón de tamaño normal. No se observa derrame pericárdico. Tiroides aumentada de tamaño, a expensas del lóbulo izquierdo, que presenta nódulos hipodensos. No se observa linfonodos mediastínicos o hiliares aumentados de tamaño. Focos de enostosis en segundo arco costal izquierdo. No se observan lesiones óseas de carácter agresivo. HALLAZGOS: Atelectasias bibasales. Mínima ateromatosis aórtica. Bocio nodular.